TC de tórax
Hallazgos: Vía aérea principal permeable, de calibre normal. Traqueostomía, bien situada. Pérdida de la morfología redondeada en la pared posterior de la tráquea superior, en una extensión de 28 mm en el eje craneocaudal, de aproximadamente 6 mm de profundidad, que se encuentra completamente cubierta por el tubo de traqueostomía y su margen inferior se ubica 15 mm por sobre el extremo distal del tubo. Extenso neumomediastino, enfisema de partes blandas cervical inferior, supraclavicular y torácico izquierdo, también de la pared abdominal superior y neumoperitoneo. No se observa neumotórax. El compromiso pulmonar bilateral similar en extensión, sin embargo, al vidrio esmerilado difuso se han agregado focos de condensación pequeños periféricos en todos los lóbulos y algunas áreas de engrosamiento septal leve. Ha aparecido una lesión de forma irregular, de pared fina, con contenido aéreo de aproximadamente 37 x 33 x 44 mm en el segmento basal anteromedial del lóbulo inferior izquierdo. Derrame pleural laminar bilateral. Dilatación del tronco de la arteria pulmonar hasta 33 mm, no evidente en examen previo. Restantes vasos del mediastino y corazón sin cambios. No se observa derrame pericárdico. Catéteres centrales periféricos bilaterales con extremos respectivas venas subclavias. Sonda enteral avanzada a estómago. Sin lesiones óseas de carácter agresivo.
Impresión: Extenso neumomediastino, enfisema de partes blandas toracoabdominal y neumoperitoneo. Signos de lesión de la pared posterior de la tráquea proximal, según lo descrito. Aparición de una cavidad aérea en el lóbulo inferior izquierdo, pudiera corresponder a un neumatocele. Dilatación de la arteria pulmonar, no evidente en examen previo. Similar extensión del compromiso pulmonar bilateral, con mayor componente condensante. Derrame pleural bilateral laminar. El resto sin cambios significativos.